TC de tórax
Descripción de hallazgos: Árbol traqueo-bronquial principal permeable. No se observa imágenes de condensación ni nódulos sospechosos. Quiste aéreo del LSD de 8 mm, sin cambios. No se observa derrame pleural ni pericárdico. Corazón de tamaño normal. Grandes vasos mediastínicos permeables, de trayecto normal. No se observa linfonodos mediastínicos aumentados de tamaño. Esqueleto torácico sin lesiones. Reservorio de quimioterapia en región pectoral derecha, con extremo distal en vena cava superior. Cambios post quirúrgicos mamarios izquierdos, con marcadores metálicos.
Impresión: Examen sin evidencia de diseminación intratorácica de primario conocido.